INFORME DE TC DE TÓRAX

HALLAZGOS:
Árbol traqueo-bronquial principal permeable. Pulmones adecuadamente insuflados. Se identifican múltiples nódulos en ambos campos pulmonares, cuyas medidas van de 4 a 13 mm. Los de mayor tamaño se ubican en el segmento lingular y segmento apical del lóbulo inferior derecho. En el estudio contrastado se visualizan defectos de llene en la zona de la bifurcación de ambas arterias principales, con mayor compromiso a derecha, que compromete la arteria principal y segmento basal lateral. Tronco de la arteria pulmonar de calibre normal limite, mide 29 mm. No hay signos de sobrecarga de ventrículo derecho. Derrame pericárdico laminar. Ateromatosis cálcica de la aorta torácico, con predominio a nivel del cayado. Linfonodos mediastínicos de tamaño normal. Corazón de tamaño normal Esqueleto torácico sin lesiones óseas traumáticas ni destructivas. Hernia hiatal

IMPRESIÓN:
Múltiples nódulos pulmonares bilaterales, que pueden corresponder a implantes secundarios. Signos de tromboembolismo pulmonar bilateral masivo, sin signos de sobrecarga ventricular derecha. Derrame pericárdico laminar. Hernia hiatal. Ateromatosis cálcica de la aortoa torácica.